TC de tórax

Descripción de hallazgos:
Vía aérea principal permeable. No se observan focos de condensación. Nódulos sólidos bien definidos, de 4 mm en segmentos anterior del lóbulo superior derecho, lateral del lóbulo medio (imagen 147 y 157), en segmento anterior de lóbulo superior izquierdo (imagen 137) y en segmentos superior y basal lateral de lóbulo inferior izquierdo (imagen 188 y 233), adosados a vaso o a la superficie pleural con aspecto de linfonodos intrapulmonares. No se observa nódulos de morfología sospechosa ni signos de enfermedad pulmonar intersticial. Superficies pleurales y mediastino sin alteraciones. Grandes vasos mediastínicos de calibre conservado. Corazón de tamaño normal. Esófago dilatado en todos sus segmentos, con contenido de retención. No se observan linfonodos mediastínicos mayores de 10 mm. Esqueleto torácico sin lesiones óseas destructivas. Nódulo hipodenso exofítico renal izquierdo de 37 mm, puede corresponder a quiste. Calcificación puntiforme en el seno renal derecho.

Impresión:
Dilatación esofágica.